Tomografía computada de tórax

Hallazgos:
Árbol tráqueo-bronquial principal permeable. Grandes vasos mediastínicos de trayecto y calibre normal. Pulmones bien insuflados, sin sombras de condensación. Pequeños nodulos pulmonares bilaterales sin cambios con respecto a examen previo. Bandas atelectasicas en la base pulmonar derecha y segmento lingular inferior. No se observa derrame pleural. No se observa linfonodos mediastínicos aumentados de tamaño. Linfonodos hiliares izquierdos calcificados. Corazón de tamaño normal.

Impresión:
Nódulos pulmonares bilaterales de naturaleza indeterminada, sin cambios respecto a examen previo.